Informe de TC de tórax

Descripción de hallazgos:
Condensación y atelectasia pulmonar derecha sin cambios significativos respecto a examen previo. El nódulo del LSI no presenta variaciones significativas respecto al examen previo, actualmente mide 26 mm. Enfisema pulmonar centrilobulillar y paraseptal bilateral. No se observa derrame pleural. Corazón de tamaño normal. Leve cantidad de líquido pericárdico. Grandes vasos mediastínicos sin variaciones. Persiste engrosamiento difuso y disminución de calibre de la arteria carótida común izquierda. Reservorio de quimioterapia en región pectoral izquierda, con catéter subclavio izquierdo con su extremo en vena cava superior. Defecto de llene parcial en la vena cava superior con aspecto de un trombo en relación al extremo distal del catéter. Linfonodos hiliares y mediastínicos de tamaño conservado. Esqueleto torácico sin alteraciones significativas.

Impresión:
Nódulo pulmonar del LSI sin variaciones significativas respecto a control previo. Condensación y cambios atelectásicos derechos sin cambios significativos respecto a examen previo. Enfisema pulmonar centrilobulillar y paraseptal bilateral. Trombosis parcial de la vena cava superior